TC DE TÓRAX

DESCRIPCIÓN DE HALLAZGOS:
Vía aérea principal permeable. No se observa imágenes de condensación. No se observa nódulos sospechosos. Pequeño nódulo de 4 mm en el segmento basal lateral del lóbulo inferior derecho. Superficies pleurales y pericardio sin alteraciones. Corazón aumentado de tamaño a expensas de cavidades izquierdas, el VI mide 65 mm. Calcificaciones gruesas en el anillo mitral. Aumento de grosor de las paredes del VI, que se adelgaza en la región apical. Fina imagen lineal hipodensa subendocárdica del tercio apical del VI, asociada a la aparición de calcificaciones en el borde libre de los músculos papilares del VI. Grandes vasos mediastínicos de calibre normal. Ateromatosis calcificadas de la aorta, origen de vasos supraaórticos y extensa de arterias coronarias. No se observa linfonodos mediastínicos aumentados de tamaño. Esqueleto torácico sin lesiones traumáticas o infiltrativas evidentes. Clips metálicos infratiroideos derechos.

IMPRESIÓN DIAGNÓSTICA:
Cardiomegalia a expensas de cavidades izquierdas, con hipertrofia, dilatación y secuelas de aspecto isquémico del VI. Ateromatosis de la aorta, troncos supraaórticos y arterias coronarias. Pequeño nódulo pulmonar basal derecho de naturaleza indeterminada.